TC DE TÓRAX
HALLAZGOS: Artefacto de movimiento que limita parcialmente el estudio. Vía aérea central permeable. Persiste engrosamiento de las paredes bronquiales. Cambios fibrocicatriciales en ambos lóbulos superiores que determinan disminución de volumen mayor en LSD, sin cambios. Atelectasia parcial del LII y la língula que determinan elevación del hemidiafragma izquierdo, de leve mayor extensión. Persisten pequeños focos de condensación y vidrio esmerilado periféricos en ambos lóbulos inferiores y língula, de leve mayor extensión. No han aparecido nuevos focos en otros segmentos. Tampoco se observa derrame pleural ni neumotórax. No se identifica adenopatías mediastínicas. Ateromatosis aortocoronaria y supraaórtica. Calcificaciones en plano valvular aórtico. Bocio multinodular. Resto sin cambios significativos que consignar.